HALLAZGOS: Lobectomía inferior izquierda. Nódulo de 3 mm en LSI (imagen 54) sin cambios. Nódulo calcificado de 3 mm en el lóbulo inferior derecho. Superficies pleurales normales, sin derrame. Grandes vasos del mediastino de trayecto y calibre conservado. Corazón de tamaño normal. Leve derrame pericárdico, sin cambios. No se observan adenopatías hiliares o mediastínicas. No se identifican lesiones óseas.
IMPRESIÓN DIAGNÓSTICA: Cambios postquirúrgicos en el pulmón izquierdo. Pequeño nódulo en el LSI de naturaleza indeterminada, sin cambios significativos respecto al examen previo.